TC de tórax
Hallazgos: Aorta torácica permeable y de calibre normal, sin imágenes parietales hiperdensas ni flap de disección. Tronco de la arteria pulmonar permeable y de calibre normal. No se observa defectos de llene que sugieran trombos en las ramas arteriales pulmonares principales. Corazón de tamaño normal. Linfonodos mediastínicos de tamaño normal. Vía aérea principal permeable. No se observan focos de condensación. Nódulo de 5 mm en segmento superior del lóbulo inferior derecho. Nódulos sólidos de 4 mm en segmentos apicoposterior del lóbulo superior izquierdo, basal lateral del lóbulo inferior derecho y lateral del lóbulo medio. Nódulos de 3 mm paracisural izquierdo, en segmento lateral del lóbulo medio y subpleurales. No se observa derrame pleural ni neumotórax. Leve dilatación de la vía biliar intrahepática.
Impresión: Nódulos pulmonares bilaterales de naturaleza indeterminada.